Informe de TC de tórax
Hallazgos: Árbol traqueo-bronquial principal permeable. Atelectasia parcial de segmentos basales izquierdos con ascenso del hemidiafragma. Atelectasia subsegmentaria basal anterior derecha. No se observa nódulos pulmonares. Mínimo enfisema centrolobulillar y paraseptal. Leve derrame pleural izquierdo. No se observa neumotórax. Superficie pericárdica sin alteraciones. Corazón de tamaño normal. Trombosis de aspecto crónico yugulo subclavio izquierda y del tronco innominado, con extensa circulación colateral paravertebral y de la pared torácica anterior y posterior. Resto de los grandes vasos mediastínicos de trayecto y calibre normales. No se observa linfonodos mediastínicos aumentados de tamaño. Linfonodo hiliar derecho de 8 mm y adenopatías paracardíacas de hasta 14 mm. Esqueleto torácico sin lesiones traumáticas ni infiltrativas evidentes. Aumento difuso de tamaño tiroideo.
Impresión: Adenopatías paracardíacas. Atelectasia en los segmentos basales del LII con ascenso del hemidriafragma. Leve derrame pleural izquierdo. Mínimo enfisema pulmonar. Trombosis de aspecto crónico yugulo subclavio izquierda y del tronco innominado, con extensa circulación colateral torácica y cervical. Bocio difuso.